Tomografía computada de tórax

Hallazgos:
Tráquea y bronquios permeables. Nódulos pulmonares sin cambios al comparar con estudios anteriores. Bandas atelectásicas - cicatriciales izquierdas, también sin variaciones. No se observa derrame pleural. Grandes vasos mediastínicos y corazón sin cambios. No han aparecido adenopatías hiliares o mediastínicas. No se identifica lesiones óseas. Nódulo tiroideo izquierdo de 7 mm. No se observa lesiones óseas destructivas.

Impresión diagnóstica:
Examen sin cambios significativos al comparar con estudios previos. Nódulos pulmonares estables.